Hallazgos: Árbol traqueo-bronquial principal permeable, con algunas secreciones. No se observa focos de condensación. Nódulo pulmonar sólido en el segmento lateral del lóbulo medio de ubicación paracisural (imagen 95) de 3 mm de diámetro. Corazón de tamaño normal. No se observa derrame pericárdico. Grandes vasos mediastínicos de trayecto y calibre normales. No se observa engrosamiento ni derrame pleural. No se observa linfonodos mediastínicos ni hiliares aumentados de tamaño. Esqueleto torácico sin lesiones traumáticas ni destructivas. Fenómenos degenerativos en la columna dorsal.
Impresión diagnóstica: Pequeño nódulo pulmonar de naturaleza indeterminada Cambios degenerativos de la columna dorsal.